TOMOGRAFÍA COMPUTADA DE TÓRAX

DESCRIPCIÓN DE HALLAZGOS:
No observo dilatación de arterias bronquiales ni evidencia de sangrado activo, las bronquiales nacen de un tronco común de 2 mm. ubicado en la aorta descendente proximal hacia anterior. Respecto a estudio precedente ha aumentado significativamente de tamaño la masa pulmonar izquierda, comprometiendo actualmente la región medial y el segmento ápico-posterior del lóbulo superior, la gran mayoría de la língula y la totalidad del lóbulo inferior izquierdo, presentándose con una masa infiltrativa con realce irregular, que determina oclusión bronquial en los segmentos pulmonares comprometidos, en el espesor de la base también se observa oclusión de la arteria interlobar izquierda. En el resto del parénquima pulmonar se advierten innumerables micronódulos, de tamaño inferior a los 3 mm, distribuidos al azar, compatible con un patrón miliar de distribución de lesiones secundarias hematógenas, hallazgo no evidente en estudio previo. Han aumentado en tamaño y número respecto a control previo, destacando la presencia de fracturas por aplastamiento de la vértebra C5 y D1 y compromiso casi completo de los cuerpos vertebrales T11 y T12. A nivel del mediastino se observa numerosos linfonodos en ubicación pre aórtica, sin variaciones significativas respecto a control previo. Corazón de tamaño normal. No observo derrame pericárdico.

IMPRESIÓN:
No observo dilatación de arterias bronquiales ni evidencia de sangrado activo. Control de neoplasia broncogénica, con significativa progresión del tamaño de la lesión principal, y aparición de un patrón miliar pulmonar difuso compatible con lesiones secundarias hematógenas. Aumento de lesiones secundarias óseas con presencia de aplastamientos vertebrales según lo descrito.